Tomografía computada de tórax

Hallazgos:
Árbol traqueobronquial principal permeable. No se observa foco de condensación ni nódulos sospechosos. No se observa derrame pleural. Corazón de tamaño normal, sin derrame pericardico. Grandes vasos mediastinicos de trayecto y calibre conservados. Pequeñas placas de ateroma calcificadas en arco aórtico y arteria subclavia izquierda. No se observan linfonodos aumentados de tamaño. En el esqueleto torácico no se identifican lesiones óseas destructivas.

Impresión:
Mínima ateroamtosis aórtica y de arteria subclavia izquierda.